TC DE TÓRAX
HALLAZGOS: Árbol tráqueo-bronquial permeable. Persiste engrosamientos pleurales apicales bilaterales y atelectasia parcial del lóbulo medio asociada a bronquiectasias cilíndricas del segmento lateral, sin cambios. También persisten sin cambios algunas bronquiectasias cilíndricas en lóbulo inferior izquierdo asociado secreción mucosa impactada. No se observa focos de condensación. Nódulo mixto del segmento basal anteromedial del lóbulo inferior izquierdo, mide 8 mm versus 12 mm en examen previo, presenta contornos mal definidos y broncograma aéreo (imagen 173). Los restantes nódulos bilaterales de hasta 5 mm no presentan cambios. Superficies pleurales normales, sin derrame. Grandes vasos mediastínicos de trayecto conservado. Pequeña saliente de perfil del aspecto lateral izquierdo del arco aórtico de 8 mm. Ateromatosis de la pared aórtica y de las arterias coronarias. Corazón de tamaño normal. No se observa derrame pericárdico. Persiste lesión polilobulada de aspecto quístico mediastínica anterior, sin cambios significativos, mide 36 mm. Linfonodos hiliares y mediastínicos de tamaño normal, algunos calcificados, sin cambios respecto a examen previo. Esqueleto torácico sin lesiones traumáticas ni infiltrativas evidentes.
IMPRESIÓN: Nódulo pulmonar mixto en el LII, de menor tamaño. Nódulo mediastínico anterior de baja densidad, que puede corresponder a un quiste, sin cambios. Pequeños nódulos pulmonares bilaterales de naturaleza indeterminada, sin cambios. Atelectasia parcial del lóbulo medio. Bronquiectasias en lóbulo inferior izquierdo y lóbulo medio.